TC DE TÓRAX
HALLAZGOS: Árbol traqueo-bronquial principal permeable. Pulmones adecuadamente insuflados. Múltiples opacidades parenquimatosas en vidrio esmerilado de distribución periférica y en todos los lóbulos pulmonares, con algunos focos de condensación ubicados en ambos lóbulos inferiores. No se observa derrame pleural. Corazón de tamaño normal. Superficie pericárdica sin alteraciones. Placas calcificadas en arteria coronaria izquierda. Grandes vasos mediastínicos de trayecto y calibre normales. No se observan linfonodos mediastínicos ni axilares aumentados de tamaño. En el esqueleto torácico no se observan lesiones destructivas. Mínimos cambios degenerativos dorsales. Nódulo tiroideo derecho de 6 mm.
IMPRESIÓN: Neumonía multifocal, con hallazgos altamente sospechosos de neumonía por COVID 19. Ateromatosis coronaria. Pequeño nódulo tiroideo derecho, se sugiere control ecográfico.